TC DE TÓRAX
ANTECEDENTES CLÍNICOS: Miopatía en estudio, sospecha paraneoplásica.
HALLAZGOS: Artefacto por movimiento respiratorio, que disminuye la calidad de imagen. Vía aérea principal permeable. No se observa focos de condensación. Nódulo pulmonar sólido de de 4 mm en el segmento medial del lóbulo medio. Bandas parenquimatosas y nódulos calcificados de aspecto residual en el segmento posterior del lóbulo superior derecho. Superficie pleural lisa, sin derrame. Grandes vasos mediastínicos permeables y de calibre normal. Defecto de llene hipodenso y dilatación de rama para el segmento basal anteromedial del lóbulo inferior izquierdo compatible con trombo, en este estudio no angiográfico.. Corazón con leve aumento de tamaño en aurícula izquierda. No se observa derrame pericárdico. Calcificaciones en arterias coronarias. Linfonodos mediastínicos normales. No se observa lesiones óseas de carácter agresivo.
IMPRESIÓN DIAGNÓSTICA: Pequeño nódulo pulmonar del lóbulo medio, de naturaleza indeterminada. Tromboembolismo pulmonar agudo segmentario basal izquierdo, sin signos de sobrecarga ventricular derecha. Ateromatosis coronaria.